TC DE TÓRAX

HALLAZGOS:
Árbol traqueobronquial principal permeable. Algunas secreciones traqueobronquiales y leve engrosamiento bronquial difuso. Pulmones sin imágenes de condensación. Pequeña área periférica y mal definida de vidrio esmerilado en la língula. Nódulos en los segmentos superior del LII de 5 mm (imagen 169, serie 1) y medial del lóbulo medio de 4 mm (imagen 224) Algunos nódulos calcificados distribuidos en forma bilateral, benignos. Superficies pleurales y pericardio sin alteraciones. Corazón de tamaño normal. Grandes vasos mediastínicos de calibre normal. Ateromatosis aórtica y de troncos arteriales supraórticos. No se observa linfonodos aumentados de tamaño. Esqueleto torácico sin lesiones de aspecto agresivo.

IMPRESIÓN:
Dos pequeños nódulos bilaterales, de naturaleza indeterminada. Pequeña área de vidrio esmerilado en la língula, inespecífica, puede ser de origen inflamatorio. Ateromatosis aórtica y supraórtica.